Tomografía computada de tórax

Hallazgos:
Aorta de calibre y trayecto normal. La aorta ascendente mide 25 mm y la aorta descendente mide 21 mm. No se observa flap de disección, hematomas murales ni úlceras penetrantes. El tronco de la arteria pulmonar mide 24 mm. Destaca prominencia de las arterias bronquiales , especialmente en la derecha que se originan de la cara lateral derecha de la aorta descendente,, aproximadamente en 20 mm caudal a la carina traqueal, donde mide 5 mm, correspondiendo a un tronco intercostal - Bronquial.. la arteria bronquial izquierda se origina desde la arteria subclavia izquierda a nivel de su origen, y mide aproximadamente 3 mm. Corazón de tamaño normal, con adecuada relación ventrículo derecho / ventrículo izquierdo (menor a uno). Pericardio fino, sin derrame. No se observan linfonodos mediastínicos aumentados de tamaño. Vía aérea central permeable. No se observan imágenes de condensación. No se observa derrame pleural ni neumotórax. Pequeños nódulos pulmonares poligonales en el lóbulo superior izquierdo, lóbulo medio y adyacente a la cisura mayor a izquierda, con aspecto de linfonodos. Pequeños nódulos pulmonares menores a 3 mm en los segmentos posteriores de ambos lóbulos inferiores, de aspecto inespecífico. Esqueleto óseo torácico sin lesiones. Pequeña hernia hiatal. En el rango de este estudio no se observa riñón derecho. El riñón izquierdo se presentan mal rotado, con desviación de la pelvis renal hacia lateral.

Impresión diagnóstica:
Dilatación de arterias bronquiales, mayor a derecha. Nódulos pulmonares con respecto del linfonodos. Malformación renal, a caracterizar con ultrasonido.